TC de tórax

Hallazgos:
Masa de mediastino anterior de aspecto neoplásico que mide 14.3 x 10.8 cm en el eje axial, de contornos bien definidos, que se extiende levemente hacia anterior en la pared torácica intercostal. Rechaza las estructuras adyacentes, particularmente el corazón, troncos supra-aórticos y vasos venosos, sin evidencias de invasión. Rodea los vasos mamarios. Con uso de contraste la lesión es heterogénea, con áreas de menor densidad que sugiere necrosis. No hay calcificaciones. En la región inferior paracardiaca se observan adenopatías de hasta 30 mm. Grandes vasos mediastínicos y corazón de tamaño normal. Derrame pericárdico moderado hacia anterior. Disminución del calibre de la traquea inferior y bronquio izquierdo por compresión. Derrame pleural moderado, sin signos de tabicación. Pulmón derecho parcialmente atelectásico dado por la masa y el derrame. En su espesor se observan al menos 9 nódulos de hasta 6 mm. EN el pulmón izquierdo no se observan lesiones.

Impresión:
Masa de mediastino anterior con aspecto de un linfoma. Un tumor de células germinales, que es parte del diagnóstico diferencial, parece menos probable. Derrame pericárdico. Derrame pleural derecho. Nódulos pulmonares derechos que debe corresponder a un compromiso secundario.